Informe de TC de tórax

Hallazgos:
Traquea permeable, de calibre conservado. Disminución de calibre de ambos bronquios principales, con oclusión del bronquio del lóbulo medio e inferior derechos, secundario a una gran masa mal definida que ocupa el lóbulo inferior derecho, y se continua con una masa de adenopatias mediastínicas confluentes y con areas de necrosis, de mayor magnitud en espacio subcarinal, pero que también compromete los espacios paratraqueal, prevascular y aortopulmonar, encontrándose en intimo contacto con la carina, bronquios principales, esófago, vena cava superior y vena ácigos. Vena cava superior permeable. Atelectasia lobar del LM. Otras adenopatias en las siguientes ubicaciones: cervicales inferiores derechas de hasta 11 mm, mediastinicas de hasta 21 mm (prevasculares, periesofagicas, paratraqueales superiores), traqueobronquial izquierda de 19 mm, yuxtafrenicas derechas de hasta 7 mm, axilares derechas de hasta 17 mm y retroperitoneal izquierda de 14 mm (a nivel del hilio renal). Todas medidas en diametro mayor. Nódulos pleurales sólidos de hasta 13 mm de diámetro, asociado a moderado derrame, de predominio en región inferior. Engrosamiento septal izquierdo, asociado a vidrio esmerilado parcheado. Se observan varios nodulos pulmonares sólidos bilaterales de hasta 11 mm. Escasos focos de enfisema pulmonar paraseptal. Grandes vasos mediastinicos de calibre conservado. Calcificaciones parietales aorticas. Falta de representacion de la vena pulmonar inferior derecha. Corazon de tamaño normal. No se observa derrame pericardico. Nodulo tiroideo derecho calcificado, de 12 mm. Lesiones hipodensas hepaticas de hasta 17 mm. Estructura osea sin hallazgos significativos.

Impresión diagnóstica:
Masa pulmonar de LID, de aspecto neoplasico, con extension a mediastino. Implantes secundarios pulmonares, pleurales a derecha, hepaticos y nodales . Nodulo tiroideo derecho.